TC DE TÓRAX

ANTECEDENTES CLÍNICOS. Shock séptico severo. Control. Descartar organizaciones. Tubo endotraqueal a 1,6 cm de la carina. Condensación atelectásica en ambos lóbulos inferiores. Moderado derrame pleural bilateral, mayor a derecha. Corazón de tamaño normal. Pericardio sin alteraciones. Grandes vasos mediastínicos de calibre conservado. La arteria pulmonar mide 28 mm, la aorta ascendente mide 37 mm y la descendente 21 mm. Sonda nasoenteral avanzada a abdomen. Vías venosas en vena cava superior. No se observan linfonodos mediastínicos, hiliares ni parietales aumentados de tamaño. Estructura ósea sin alteraciones significativas.

IMPRESIÓN DIAGNÓSTICA:
Condensación atelectásica en ambos lóbulos inferiores, asociado a moderado derrame pleural bilateral.